HALLAZGOS:
Derrame pleural bilateral con componente hematico, de mayor cuantía respecto al examen previo, mayor a derecha, en donde se asocia a escaso contenido aereo sin una distribución normal en declive, sugentes de loculaciones, y atelectasia pasiva del LID y de los segmentos posterior y anterior del LSD. A izquierda, el derrame tambien presenta loculaciones basales y se asocia a atelectasia pasiva de los segmentos basales del LII. Tubo de drenaje pleural derecho con extremo en receso acigoesofagico y otro dirigido al vertice. Escaso neumotórax basal izquierdo. Vía aérea principal con tubo endotraqueal con extremo a 5 cm de la carina. Persiste leve defecto en la pared posterior de la tráquea , ha disminuido la cantidad de gas en el mediastino, hay cambios inflamatorios del tejido adiposo mediastinico sin evidentes colecciones. Leve a moderado derrame pericárdico que ha aumentado de cuantía respecto a examen previo. Clips quirúrgicos en mediastino. Se ha retirado uno de los drenajes en mediastino posterior. Catéter venoso central derecho con extremo insinuado en vena cava superior. Esqueleto torácico sin evidencias de lesion osea destructiva.

IMPRESIÓN:
Aumento de derrame pleural bilateral de mayor cuantia respecto a examen previo, asociado a loculaciones y atelectasia pasiva bilateral. Presenta componente hematico. Aumento de derrame pericárdico. Lesión de pared posterior de la tráquea actualmente contenida.